Hallazgos: Examen técnicamente adecuado, con buena opacificación de la arteria pulmonar y sus ramas. No se observan defectos de llene en el árbol arterial pulmonar compatibles con trombos. Tronco de la arteria pulmonar de 28 mm de diámetro. Corazón de tamaño globalmente aumentado, con crecimiento mayor en las cámaras cardiacas derechas, especialmente la aurícula. Persiste reemplazo adiposo en la pared del ápex ventricular izquierdo, sin cambios. Cambios postquirúrgicos a nivel del anillo valvular tricuspídeo. Esternotomía con alambres contínuos y tubos de drenaje en mediastino anterior y en cavidad pleural izquierda, con leve cantidad de neumomediastino. Electrodos de estimulación miocárdica. No se observa linfonodos mediastínicos aumentados de tamaño. Superficies pleurales y pericardio sin alteraciones. Árbol traqueo-bronquial principal permeable con contenido de aspecto mucoso a nivel de la tráquea. Pulmones hipoinsuflados, con áreas en mosaico en forma bilateral que pueden estar en el mismo cotexto. No se observan imágenes de condensación ni nódulos de aspecto sospechoso. Derrame pleural bilateral, de mayor cuantía a derecha. Se asocian a fenómenos atelectásicos pasivos bibasales. Esqueleto torácico sin lesiones traumáticas ni infiltrativas evidentes.
Impresión: Examen sin evidencias de tromboembolismo pulmonar. Cardiomegalia con mayor tamaño de cámaras derechas. Derrame pleural bilateral de predominio a derecha, asociado a fenómenos atelectásicos bibasales. Cambios postquirúrgicos del anillo valvular tricuspídeo. Leve cantidad de neumomediastino ¿postquirúrgico? Se sugiere controlar.